Hallazgos: Árbol tráqueo-bronquial principal permeable. Grandes vasos mediastínicos de trayecto y calibre normal. Pulmones bien insuflados, se observan múltiples imágenes nodulares, distribuidas al azar, siendo las de mayor tamaño; una de 11mm de diámetro en el lóbulo inferior derecho segmento anterior basal y otra de 12mm de diámetro en el lóbulo inferior derecho segmento posterior basal. Sin imágenes de condensación. No se observa derrame pleural ni neumotórax. No se observa linfonodos mediastínicos aumentados de tamaño. Corazón de tamaño normal.
Impresión: Múltiples nódulos pulmonares bilaterales, compatibles con implantes secundarios.